Descripción de hallazgos: Árbol traqueo-bronquial principal permeable. No identifico imágenes de condensación ni nódulos. Discreto retículo basal con compromiso subpleural bilateral mayor a derecha, a este nivel se identifican algunas bronquiectasias y bronquiolectasias por tracción. Superficies pleurales pericardio de tamaño normal. Corazón de tamaño normal. Grandes vasos mediastínicos de calibre y trayecto conservado. Ateromatosis parcialmente calcificada del arco aórtico de la aorta descendente de origen de vasos supraaórticos de las arterias coronarias. No identifico linfonodos mediastínicos aumentados de tamaño. Esqueleto torácico sin lesiones óseas traumáticas ni destructivas evidentes.. No se dorsal multisegmentaria.
Impresión: Discreto retículo basal bilateral de predominio a derecha que puede estar en contexto de una enfermedad pulmonar difusa inicial.